Informe de TC de tórax

Hallazgos:
Vía aérea principal permeable con algunas secreciones en tráquea. No se observa focos de condensación. Opacidad nodular en vidrio esmerilado peribroncovascular en el segmento anterior del lóbulo superior izquierdo de 8 mm (imagen 69). Bandas atelectásicas en língula y lóbulos inferiores. Nódulos sólidos de 4 mm en segmento anterior del lóbulo superior derecho (img 104-113) y anterior del lóbulo superior izquierdo (73).. Otros pequeños nódulos poligonales en ambas cisuras oblicuas con aspecto de linfonodos. No se identifica derrame pleural ni neumotórax. Corazón de tamaño normal. No se identifica derrame pericárdico. Calcificaciones en arterias coronarias. Grandes vasos mediastínicos de trayecto y calibre normales. Leve ateromatosis cálcica de la aorta y troncos supraaórticos. No se observa linfonodos mediastínicos aumentados de tamaño. No se identifica lesiones óseas de aspecto agresivo en esqueleto torácico. Cálculos en la vesícula biliar.

Impresión:
Sin evidencias de neumonía. Opacidad nodular en vidrio esmerilado en el lóbulo superior izquierdo, de naturaleza indeterminada. Ateromatosis aortocoronaria. Colelitiasis.